TC DE TÓRAX
HALLAZGOS: Grandes vasos mediastínicos de calibre normal. Tubo endotraqueal centrado, con extremo distal ubicado en inicio bronquio fuente izquierdo. Atelectasia parcial de lóbulo inferior derecho, izquierdo y língula, asociado a derrame pleural leve, mayor a izquierda. Consolidacion peribronquial lingular inferior. Adenopatías mediastínicas paratraqueales superiores e inferiores derechas, de hasta 12 mm-. Tamaño cardíaco normal. No se observan lesiones óseas toráxicas traumáticas o destructivas. Sonda enteral con extremo distal situado en estómago.
IMPRESIÓN DIAGNÓSTICA: Atelectasia parcial de lóbulo inferior derecho, izquierdo y consolidación en la língula, derrame pleural leve. Tubo endotraqueal con extremo distal en bronquio fuente izquierdo.